Tomografía computada de tórax
Hallazgos: Árbol traqueo bronquial principal permeable. No se observan focos de condensación ni nódulos pulmonares sospechosos. No se observa derrame pleural. Corazón de tamaño conservado. Se observa receso pericárdico superior alto prominente en región paratraqueal derecha. No observo linfonodos mediastínicos aumentados de tamaño. Grandes vasos mediastínicos de calibre y trayecto conservados. Placas calcificadas aórticas y de arterias coronarias. Voluminosa placa no calcificada, y que provoca una leve estenosis, en el origen de arteria subclavia izquierda. Esqueleto torácico sin lesiones infiltrativas ni traumáticas evidentes.
Impresión diagnóstica: No se demostró evidencia de diseminación torácica. Ateromatosis aórtica, de troncos supraaórticos y arterias coronarias.